Hallazgos:
Árbol traqueo-bronquial principal permeable. Opacidad de relleno alveolar triangular de base pleural en el segmento basal lateral del lóbulo inferior derecho compatible con infarto pulmonar, de leve menor tamaño respecto a examen previo. Opacidades en vidrio esmerilado nodulares, mal delimitadas, periféricas y bronquiolocéntricas de mayor tamaño respecto al estudio previo, especialmente las ubicadas en los segmentos lateral del lóbulo medio de 24 mm (imagen 40), segmento lingular superior de 17 mm (imagen 212), segmento basal lateral del lóbulo inferior izquierdo de 15 mm (imagen 249) y segmento basal posterior del lóbulo inferior izquierdo de 16 mm (imagen 218). Opacidades reticulares periféricas en ambas bases sin cambios significativos. Superficies pleurales sin alteraciones. Corazón de tamaño normal. Pericardio sin alteraciones. Grandes vasos mediastínicos de trayecto y calibre conservado. No se identifican linfonodos mediastínicos aumentados de tamaño. Esqueleto torácico sin lesiones. Hígado con disminución difusa de su densidad, sin cambios.

Impresión:
Enfermedad pulmonar difusa con elementos de fibrosis, con patrón inconsistente de UIP. Opacidades nodulares en vidrio esmerilado de mayor tamaño respecto a examen previo. De acuerdo a su antecedente clínico, pueden estar en el contexto de focos de neumonía organizada. Infarto pulmonar antiguo en lóbulo inferior derecho en evolución. Esteatosis hepática difusa.